Hallazgos:
Árbol traqueo-bronquial principal permeable. No se observan imágenes de condensación. Finas opacidades reticulares en regiones posteriores, posiblemente por decúbito. El nódulo del LSI (imagen 140) es tenuemente visible en este examen. Ha aparecido un pequeño nódulo sólido de 4mm en el segmento anterior del LSD (imagen 200). Superficie pleural y pericárdica sin alteraciones. Silueta cardíaca de tamaño normal. Grandes vasos mediastínicos de calibre y trayectos conservados. Escasas calcificaciones parietales en arco aórtico y aorta descendente. Linfoadenopatía para-aórtica de 10mm, sin cambios. Se observan además algunos linfonodos mediastínicos para-traqueales e infracarinales, todos menores de 10 mm y sin variación significativa con examen previo. Glándula tiroides aumentada de tamaño. Esqueleto óseo sin lesiones de aspecto agresivo. Hernia hiatal por deslizamiento. Lesión lipomatosa infraespinosa derecha, sin cambios.

Impresión:
Nódulo del LSi tenuemente visible en el presente estudio. Ha aparecido un pequeño nódulo pulmonar en el LSD, indeterminado. Estabilidad de la linfoadenopatía para-aórtica. Resto del estudio sin cambios.